HALLAZGOS:
Árbol traqueo bronquial principal permeable. En el parénquima pulmonar hay múltiples nódulos bien delimitados de distintos tamaños y distribuidos al azar en ambos campos pulmonares, los de mayor tamaño corresponden a un nódulo de 19 mm en el segmento apical del lóbulo superior derecho, uno de 14 mm en el segmento superior del lóbulo inferior izquierdo, uno de 2,2 cm en el segmento lateral del lóbulo medio, uno de 13 mm en este mismo segmento y uno de 13 mm en el segmento basal lateral del lóbulo inferior izquierdo. Extensas adenopatías mediastínicas en ubicación para traqueal superior, inferior y sub carinales, conformando conglomerado, también hay adenopatías en ambos hilios pulmonares, mayor a derecha. Las estructuras vasculares mediastínicas son de calibre normal. Corazón de tamaño normal. No hay alteraciones peri cardicas ni derrame pleural. Se advierte una lesión lítica bien delimitada en el tercer arco costal derecho y una lesión esclerótica en el quinto arco costal anterior derecho. En el sexto cuerpo vertebral dorsal se observa una lesión esclerótica mal delimitada.

IMPRESIÓN:
Múltiples nódulos pulmonares, adenopatías mediastínicas y lesiones óseas con aspecto de implantes secundarios.